INFORME DE TC DE TÓRAX

DESCRIPCIÓN DE HALLAZGOS:
Árbol tráqueo-bronquial principal permeable. Persiste pequeño opacidad alveolar en el segmento basal posterior del LID, asociado a algunas bronquiolectasias adyacentes y mínima retracción pleural, sin cambios. Bandas atelectasicas en los segmentos basales posteriores de los lóbulos inferiores y en el segmento lateral del LM. Pequeñas bronquiolectasias cilíndricas en el segmento lingular inferior del LSI. No se observa derrame pleural. Persisten sin cambios engrosamiento pleurales de los lóbulos superiores calcificados, mayores a derecha. Corazón de tamaño normal. No se observa derrame pericárdico. Grandes vasos mediastínicos de trayecto y calibre normales. Ateromatosis cálcica en aorta y ramas principales. No se observa adenopatías mediastínicas. Signos de fractura antigua en la sexto arco costal anterior izquierdo. Lesión focal hepática, en el segmento II, ovalada, hipodensa, mide hasta 17 mm, posiblemente quiste, sin cambios.

IMPRESIÓN DIAGNÓSTICA:
Opacidad alveolar basal derecha, inespecífica, sin cambios respecto estudio previo. Resto del estudio sin variaciones significativas.